Tomografía computada de tórax

Hallazgos:
Árbol tráqueo-bronquial principal permeable. Grandes vasos mediastínicos de trayecto y calibre normales, con placas de ateroma calcificadas en la aorta. Pulmones bien insuflados, sin imágenes de condensación. Pequeños nódulos pulmonares bilaterales sin cambios con respecto a examen previo. No se observa derrame pleural. No se observa linfonodos mediastínicos aumentados de tamaño. Corazón de tamaño normal. Colelitiasis.

Impresión diagnóstica:
Nódulos pulmonares de naturaleza indeterminada estables en tamaño. Ateromatosis calcica aortica. Colelitiasis.